DESCRIPCIÓN DE HALLAZGOS:
Árbol traqueobronquial principal permeable. Pequeños focos de vidrio esmerilado en segmento basal lateral del lóbulo inferior izquierda y lateral del lóbulo medio. Fino retículo con respeto subpleural en el aspecto posterior de ambos lóbulos inferiores, mayor a derecha, asociado a algunas bronquiolectasias por tracción. Algunos signos de congestión pulmonar caracterizados por engrosamiento septal liso de predominio en ambas bases. Se identifican mismas anteriores quistes pulmonares que se distribuyen en todos los lóbulos pulmonares. Superficies pleurales y pericardio sin alteraciones. Corazón de tamaño normal. Grandes vasos mediastínicos de trayecto de calibre normal. Ateromatosis aórtica y coronaria. No se identifican linfonodos mediastínicos mayores de 10 mm. No se observan lesiones óseas de aspecto agresivo. Espondilosis dorsal con osificación del ligamento longitudinal anterior desde T4 a T12. En el tejido celular subcutáneo dorsal derecho a la altura de T11 se identifican dos quistes de hasta 30 mm, que contactan con el plano dermo-epidérmico.

IMPRESIÓN:
Pequeños focos de vidrio esmerilado que puede estar en contexto de proceso inflamatorio infeccioso, con patrón indeterminado para COVID19. Fino retículo con respeto subpleural en ambas bases, inespecífico, se sugiere controlar. Quistes pulmonares bilaterales. Quistes en el tejido celular subcutáneo basal derecho, que pueden corresponder a quistes epidérmicos. Espondilosis dorsal multisegmentaria con osificación del ligamento longitudinal anterior.